Hallazgos:
Árbol traqueo-bronquial principal permeable. Escasas secreciones traqueobronquiales. Leve engrosamiento bronquial. Persiste la masa hiliar izquierda ya conocida, que mide 16 x 31 x 30 mm en sus ejes transverso, anteroposterior y longitudinal respectivamente, sin cambios significativos de tamaño al comparar con estudio previo. La lesión descrita contacta las ramas de la arteria pulmonar para lóbulo superior derecho y determina estenosis del bronquio lobar superior y en menor medida para la língula, asociando imágenes de condensación - atelectasias del segmento apicoposterior del lóbulo superior izquierdo y algunas bandas en língula, posiblemente post obstructivas. No se identifican nódulos sospechosos. Superficies pleurales y pericardio sin alteraciones. Adenopatía paratraqueal inferior izquierda de 9 mm, de menor tamaño con respecto al estudio previo (antes 11 mm). Linfonodos hiliares bilaterales de hasta 8 mm. Pequeños linfonodos epipericardicos de hasta 5 mm, sin cambios significativos. Corazón de tamaño normal. Calcificaciones en vasos coronarios y en el plano valvular aórtico. Grandes vasos mediastínicos de trayecto y calibre normales. Aorta y vasos supraaórticos con placas ateromatosas hipodensas parcialmente calcificadas. No se identifican lesiones de aspecto agresivo evidentes en el esqueleto torácico. Cambios degenerativos en la columna dorsal. Tiroides aumentada de tamaño insinuándose hacia el mediastino superior, con múltiples nódulos hipodensos bilaterales, algunos de ellos calcificados y de hasta 20 mm.

Impresión diagnóstica:
Masa hiliar izquierda conocida, que determina estenosis para bronquios del lóbulo superior derecho y língula, estable en tamaño. Adenopatía paratraqueal izquierda, de menor tamaño. Ateromatosis aortocoronaria y de vasos supraaórticos. Bocio multinodular.